TC DE TÓRAX

HALLAZGOS:
Arbol traqueobronquial principal permeable. Tubo traqueal bien posicionado. Se observa un extenso defecto de la pared traqueal póstero-lateral derecha, de aproximadamente 3,5 cm caudal al cartílago tiroides, el defecto mide aproximadamente 7 x 12 mm y se encuentra cubierto por el cuff de tubo endotraqueal. Adyacente a este defecto se encuentra una colección de gas, que mide 9 x 13 cm, y se distribuye por el vértice del campo pulmonar derecho, aparentemente comunicando también con la región proximal de estómago ascendido, posiblemente a nivel de la anastomosis. No se observa áreas de condensación, atelectasia pasiva de segmentos basales de ambos lóbulos inferiores. Escaso enfisema de partes blandas de pared torácica derecha subescapular. Colección hidroaérea por delante del tronco venoso izquierdo y por detrás del manubrio esternal, que se extiende hacia caudal hasta la región prevascular, mide aproximadamente 2,5 cm de espesor, no ha variado significativamente respecto a una imagen líquida visible en control previo en cuanto a su tamaño, que presenta mayor cantidad de gas. No se observa aumento de la densidad tomográfica del tejido adiposo mediastínico. El estómago ascendido se observa prácticamente colapsado, presentando en su volumen un acúmulo alargado de medio de contraste baritado. Derrame pleural bilateral de moderada cuantía, a derecha con realce de las hojas pleurales. Corazón de tamaño normal. No observo neumotórax. Hay una vía venosa por vía yugular interna derecha que tiene su extremo distal en vena cava superior.

IMPRESIÓN:
Extensa solución de continuidad de la pared traqueal póstero-lateral derecha con formación de una colección de gas peritraqueal que también comunica con estómago ascendido a nivel de la anastomosis proximal. Colección hidroaérea del mediastino ántero-superior, con mayor componente de gas que en estudio previo. No se observa signos de mediastinitis difusa. Derrame pleural bilateral, a derecha con signos de estar complicado (realce pleural).